Informe de TC de tórax
Antecedentes clínicos: Síndrome febril. VIH
Hallazgos: Tráquea y bronquios permeables, de calibre normal. No se observan focos de condensación ni nódulos sospechosos. Superficies pleurales normales. Aorta torácica y tronco la arteria pulmonar de calibre normales. Corazón de tamaño normal. No se observan adenopatías mediastínicas o hiliares. Estructura ósea sin lesiones.
Impresión: Examen sin hallazgos sugerentes de un compromiso infeccioso en el tórax.